Tomografía computada de tórax
Hallazgos: Traquea y bronquios principales permeables. Campos pulmonares bien expandidos . foco de condensación en lóbulo medio. No se observa derrame pleural. Corazón de tamaño normal. No hay derrame pericardio . No hay signos de tromboembolismo pulmonar.
Impresión: Foco de condensación neumonico en lóbulo medio.